Hallazgos:
Examen técnicamente adecuado, con buena opacificación de la arteria pulmonar y sus ramas. No se observan defectos de llene en el árbol arterial pulmonar compatibles con trombos. Tronco de la arteria pulmonar de 31 mm de diámetro, sin cambios. Resto de los grandes vasos mediastínicos sin alteraciones. Pequeña placa ateroma calcificada en origen de la arteria subclavia derecha, no obstructiva. Cámaras cardiacas de tamaño conservado, con relación VD/VI < 1. En el parénquima pulmonar han disminuido en extensión los focos de condensación distensión periférica y peribroncovascular presentes en todos los lóbulos pulmonares, algunos con patrón perilobulillar sugerentes de organización. Ya no se observa vidrio esmerilado. No ha aparecido derrame pleural ni neumotórax. Vía aérea principal permeable. Diminución del número de adenopatías subaórticas de aspecto reactivo. Esqueleto torácico sin lesiones traumáticas ni destructivas. Esteatosis hepática sin cambios.

Impresión:
Examen sin evidencias de tromboembolismo pulmonar. Disminución de la extensión de los focos de condensación con patrón altamente sugerente de neumonía COVID-19. Resto del estudio sin cambios.